TC DE TÓRAX
HALLAZGOS: Examen limitado por artefacto de movimiento. Árbol traqueo-bronquial principal permeable. No se identifica imágenes de condensación ni nódulos sospechosos. Atelectasias subsegmentarias en ambos segmentos basales posteriores de lóbulos inferiores. Leve enfisema centrolobulillar y paraseptal de predominio en los lóbulos superiores. No se identifica derrame pleural. Corazón de tamaño conservado. No se observa derrame pericárdico. Grandes vasos mediastínicos de calibre y trayecto conservados. Ateromatosis calcificada en el arco aórtico. No se reconoce de adenopatías hiliares o mediastínicas. Esqueleto sin lesiones infiltrativas evidentes.
IMPRESIÓN: Leve enfisema pulmonar. Ateromatosis calcificada aórtica.